INFORME DE TC DE TÓRAX
HALLAZGOS: Aorta torácica de calibre conservado en todos sus segmentos. Extensa enfermedad ateromatosa aórtica caracterizada por la presencia de numerosos placas hipodensas de superficie irregular, algunas parcialmente calcificadas y que se extienden predominantemente desde el arco aórtico hacia distal. En particular se identifican algunas placas ulceradas de aspecto vulnerable en cayado y aorta torácica descendente. No se observan cambios inflamatorios periaórticos, flaps de disección ni imágenes sugerentes de hematoma intramural. Las medidas de la aorta son: Anillo valvular 25 x 19mm Porción sinusal 36 mm Unión sinotubular 28,5 mm Aorta ascendente proximal 32 mm Diámetro máximo aorta ascendente 34 mm. Istmo 32 mm. Aorta descendente 26 mm, con lumen efectivo mínimo de 18 mm en el segmento supradiafragmático. Además se observa considerable compromiso ateromatoso de los vasos supraaórticos, algo mayor en el origen de las arterias subclavia izquierda y tronco braquiocefálico, caracterizado por la presencia de placas hipodensas, algunas de superficie irregular y con escasas calcificaciones. No se identifican segmentos estenóticos significativos en los segmentos visibles. Tronco de la arteria pulmonar mide 27 mm de diámetro. Corazón de tamaño conservado. El ventrículo izquierdo muestra leve engrosamiento septal de hasta 13 mm, identificando adelgazamiento y reemplazo graso de la pared anterolateral en sus tercios medio y apical. Extensas calcificaciones en vasos coronarios izquierdos. Stents coronarios en ADA y circunfleja. Calcificaciones en el plano valvular aórtico. Linfonodos mediastínicos menores de 10 mm. Mínimo derrame pericárdico. No se identifica derrame pleural. Árbol traqueo-bronquial principal permeable. No se observan imágenes de condensación ni nódulos sospechosos. Esqueleto torácico sin lesiones de aspecto infiltrativo ni destructivo evidentes. Cambios degenerativos en columna dorsal.
IMPRESIÓN: Extensa enfermedad ateromatosa aórtica y de vasos supraaórticos, con placas aórticas de aspecto vulnerable según lo descrito. Enfermedad ateromatosa coronaria, con stents en vasos coronarios izquierdos. Signos de infarto antiguo al miocardio e hipertrofia ventricular izquierda. Mínimo derrame pericárdico.